TOMOGRAFÍA COMPUTADA DE TÓRAX

HALLAZGOS:
Examen técnicamente adecuado, con buena opacificación de la arteria pulmonar y sus ramas. No se observan defectos de llene en el árbol arterial pulmonar compatibles con trombos. Tronco de la arteria pulmonar de2 4 mm de diámetro. Dilatación de cámaras cardíacas derechas, con una relación con relación VD/VI > 1. Tráquea y bronquios permeables y de calibre normal. Severo enfisema centrolobulillar y paraseptal. Opacidades reticulares periféricas bilaterales con imágenes de panalización en ambos pulmones, de predominio basal. Bronquiectasias por tracción en relación a los focos de fibrosis descritos. No se observan nódulos pulmonares mayores a 4 mm ni focos de condensación. Superficies pleurales normales. Ateromatosis aortocoronaria. Corazón de tamaño normal. Linfonodos mediastínicos de tamaño normal.

IMPRESIÓN:
Examen sin evidencias de tromboembolismo pulmonar. Signos de enfermedad pulmonar intersticial difusa, compatible con UIP. Signos de hipertensión por pulmonar, con dilatación de cámaras derechas. Severo enfisema centrolobulillar y paraseptal. Ateromatosis aortocoronaria.